Tomografía computada de tórax

Hallazgos:
Árbol traqueo-bronquial principal permeable. Pulmones sin imágenes de condensación ni nódulos mayores de 5 mm. Finas bandas atelectasias subsegmentarias en segmentos basales de ambos pulmones. Superficies pleurales y pericardio sin alteraciones. No hay signos de derrame. Corazón de tamaño normal. Grandes vasos mediastínicos de trayecto y calibre normales. No se observa linfonodos mediastínicos aumentados de tamaño. Esqueleto torácico sin lesiones destructivas ni infiltrativas evidentes. Aparente ascenso de la unión esófago-gástrica y contenido adiposo al mediastino posterior.

Impresión diagnóstica:
Atelectasias subsegmentarias en ambas bases pulmonares. Aparente hernia hiatal.